TC de tórax

Hallazgos:
Tubo endotraqueal con extremo distal a 20 mm de la carina. Leve engrosamiento bronquial bilateral, asociado a distorsión de la arquitectura del árbol bronquial del ni algunas secreciones en bronquios periféricos bibasales. Enfermedad pulmonar difusa fibrosante caracterizada por retículo periférico, engrosamiento septal e irregular bilateral, bronquiolectasias y bronquiectasias por tracción y panal en ambas bases, cambios que presentan discreta progresión con respecto último estudio. Persiste el área de atrapamiento aéreo del segmento medial del lóbulo medio, sin variaciones significativas. Focos de condensación en ambas bases pulmonares y en el segmento posterior del lóbulo superior derecho y áreas de vidrio esmerilado asociadas. pleura y pericardio sin alteraciones. Corazón de tamaño normal. Grandes vasos mediastínicos de trayecto calibre normal. Ateromatosis aórtica calcificada. No se identifican linfonodos mediastínicos ni hiliares aumentados de tamaño. Esqueleto óseo sin lesiones traumáticas ni de aspecto agresivo.

Impresión:
Enfermedad pulmonar difusa fibrosante conocida, con signos progresión y focos de condensaciones bilaterales de posible origen inflamatorio - Infeccioso sobreagregados.